HALLAZGOS: Tubo traqueal con su extremo distal a nivel de la carina. El bronquio fuente derecho se encuentra parcialmente ocupado por material espumoso, compatible con secreciones. Bronquio izquierdo permeable. El parénquima pulmonar muestra múltiples focos de relleno alveolar peribronquiales, y algunos nódulos que no eran evidentes que no estaban presente en angiotomografía del 17 de septiembre. El derrame pleural bilateral ha aumentado, siendo actualmente moderado y determina atelectasia parcial de los lóbulos inferiores, cave consignar condensación tumefacta del lóbulo inferior derecho. Aorta de calibre normal. Arteria pulmonar aumentada de calibre. Corazón aumentado de tamaño. Hipertrofia del ventrículo izquierdo. Persiste un trombo a nivel del extremo distal del catéter en la vena cava superior, de morfología lineal, que no ha variado desde el estudio previo. Adenopatías mediastínicas paratraqueales y subcarinales. Mínimo derrame pericárdico. Extenso edema difuso bilateral. Alteración difusa de la estructura ósea, asociado a múltiples fracturas costales de arcos posteriores parcialmente consolidadas.
IMPRESIÓN: Alteración difusa de la estructura ósea en el contexto de su enfermedad de base. Signos de neumonia multifocal extensa que no estaban presentes en el estudio previo. Derrame pleural bilateral en aumento. Trombo de la vena cava superior parcialmente oclusivo, estable. Ocupación por secreciones del bronquio fuente derecho, parcial.